TC DE TÓRAX
DESCRIPCIÓN DE HALLAZGOS: Tráquea y bronquios principales permeables, de calibre normal. Pulmones sin condensación, derrame pleural ni neumotórax. Tenue foco de vidrio esmerilado peribroncovascular lingular superior. No se identifica nódulos pulmonares. Atelectasias subsegmentarias en lóbulos inferiores. No se observa linfonodos mediastínicos mayores de 10 mm. Corazón de tamaño normal. Sin derrame pericárdico. Grandes vasos mediastínicos de trayecto y calibre normal. Leve engrosamiento parietal difuso del esófago, sin alteraciones del tejido adiposo circundante. Esqueleto torácico sin lesiones infiltrativas ni traumáticas evidentes. Espondilosis dorsal.
IMPRESIÓN: Estudio sin evidencia de diseminación. Tenue foco de vidrio esmerilado en la língula, posiblemente inflamatorio. Leve engrosamiento parietal difuso del esófago, inespecífico, pudiera ser de origen inflamatorio.